TC de tórax
Hallazgos: Árbol traqueo-bronquial principal permeable. Bronquiectasias cilíndricas y bronquiolectasias por tracción de predominio en lóbulos inferiores, asociadas a retículo de distribución subpleural y peribroncovascular bilateral, con discreto predominio en las bases. No se observa imágenes de condensación ni panalización. También hay un tenue patrón de atenuación en mosaico y opacidades parcheadas peribroncovasculares en vidrio esmerilado. Algunos nódulos sólidos bilaterales, el mayor de éstos mide 10 mm y se encuentra en el segmento medial del LM (imagen 156). Micronódulos subpleurales bilaterales calcificados, benignos. Superficies pleurales y pericardio sin alteraciones. Corazón de tamaño normal. Grandes vasos mediastínicos de trayecto y calibre normales. Tronco de la arteria pulmonar mide 27 mm. Linfonodos de 12mm, ubicados en región subaórtica e hiliar derecha. Resto de linfonodos mediastínicos y axilares de tamaño normal. Esqueleto torácico sin lesiones traumáticas ni infiltrativas evidentes. Disminución difusa de la densidad hepática, compatible con esteatosis.
Impresión diagnóstica: Enfermedad pulmonar intersticial fibrosante, inconsistente con UIP. Considerar neumonitis por hipersensibilidad crónica y colagenopatía como diagnósticos diferenciales. Linfoadenopatías subaórtica e hiliar derecha. Nódulos pulmonares bilaterales de naturaleza indeterminada.